TC de tórax
Hallazgos: Árbol traqueo-bronquial principal permeable. Pequeños divertículos traqueobronquiales. No se observan focos de condensación. Nódulos sólidos de 5 mm en segmento lateral del lóbulo inferior derecho (imagen 233), y de 3 mm en segmento anterior del lóbulo superior derecho (imagen 145). Nódulo sólido pericisural triangular adyacente a cisura mayor izquierda, con aspecto de linfonodo intrapulmonar. No se observa derrame pleural. Corazón de tamaño normal. Pericardio sin alteraciones. Grandes vasos mediastínicos permeables, de calibre y trayecto normales Arteria vertebral izquierda nace directamente del cayado aórtico. No se observan linfonodos mediastínicos aumentado de tamaño. Esqueleto torácico sin lesiones destructivas.
Impresión: Pequeños nódulos pulmonares de naturaleza indeterminada.